INFORME DE TC DE TÓRAX
HALLAZGOS: Vía aérea principal permeable. No se observa focos de condensación ni nódulos pulmonares. Superficie pleural lisa, sin derrame. Grandes vasos mediastínicos de calibre conservado, permeables. Arteria subclavia derecha aberrante, como variante anatómica. Corazón de tamaño normal, no se observa derrame pericárdico. No se identifican adenopatías. Esqueleto torácico sin lesiones destructivas o traumáticas.
IMPRESIÓN: Sin hallazgos patológicos.